INFORME DE TC DE TÓRAX
HALLAZGOS: Tráquea y bronquios principales permeables. El nódulo en el segmento ápico-posterior del lóbulo superior izquierdo ha disminuido de tamaño, mide actualmente 5 mm (antes medía 6 mm) y el nódulo en el segmento superior del lóbulo inferior izquierdo también ha disminuido de tamaño, actualmente mide 3 mm (antes 4 mm). Restantes nódulos y opacidades focales irregulares no han presentado cambios respecto a estudios previos. Bandas atelectásicas bibasales. No se observa derrame pleural. Corazón de tamaño normal. Pericardio sin lesiones. Grandes vasos mediastínicos de calibre normal. Arteria subclavia derecha aberrante. Placas ateromatosas calcificadas en arco aórtico. No se observan linfonodos mediastínicos aumentados de tamaño. Quiste renal izquierdo con contenido denso sin cambios.
IMPRESIÓN DIAGNÓSTICA: Control de Ca tiroides con disminución de tamaño de nódulos pulmonares izquierdos respecto a estudio previo. Resto de estudio sin cambios significativos.